Informe de TC de tórax

Descripción de hallazgos:
Árbol tráqueo-bronquial principal permeable. Pequeño traqueocele posterolateral de 3 mm. Engrosamiento parietal de bronquios principales, segmentarios y subsegmentarios. No se observan imágenes de condensación. Enfisema paraseptal y algunas áreas de compromiso centrolobulillar, principalmente en lóbulos superiores. Cicatrices retráctiles en ambos ápices pulmonares, de aspecto secuelar, con principal compromiso a izquierda, donde se observa engrosamiento pleural adyacente. Granulomas pulmonares calcificados. Aumento de densidad en vidrio esmerilado difuso bilateral. Septos interlobulillares engrosados, de predominio bibasal, asociado a áreas bien delimitadas hipodensas, que no se modifican en adquisiciones post espiración. No se observa derrame pleural, ni neumotórax. Aorta ascendente mide 31 mm. Tronco de arteria pulmonar mide 26 mm, a 3 cms de su bifurcación. Linfonodos mediastínicos de tamaño normal, algunos de ellos calcificados. Corazón de tamaño normal. No se observa derrame pericárdico. Hernia hiatal por deslizamiento.

Impresión diagnóstica:
Enfisema pulmonar. Vidrio esmerilado difuso y engrosamiento bronquial bilateral que puede ser manifestación de edema intersticial. Leves cambios cicatriciales bilaterales asociado a engrosamiento pleural apical izquierdo compatible con secuelas de TBC.